Tomografía computada de tórax
Descripción de hallazgos: Árbol traqueo-bronquial principal permeable. Algunas secreciones en el bronquio fuente derecho. Derrame pleural bilateral de leve cuantía, algo mayor a derecha, con pequeñas atelectasias pasivas bibasales. Engrosamiento del intersticio peribronconvascular e interlobulillar, con algunas áreas de vidrio esmerilado, de predominio central, algo mayor a derecha. Nódulos pulmonares bilaterales, poco definidos, variables en tamaño entre menos de 1 mm y 8 mm. Linfonodos aumentados de tamaño supraclaviculares izquierdos, mediastínicos prevasculares, paratraqueales superiores derechas, inferiores bilaterales, subcarinales, subaórticos, paraaorticos, retrocrurales e hiliares bilaterales hasta 22 mm en la región paratraqueal inferior izquierda. Corazón de tamaño normal. Pericardio sin alteraciones. Calcificaciones valvulares mitral y aórtica. Grandes vasos mediastínicos de trayecto y calibre normal, permeables. Ateromatosis calcificada de arterias aorta, sus ramas supraaórticas y coronarias. Disminución de altura de cuerpos vertebrales dorsales medios.
Impresión diagnóstica: Compromiso intersticial pulmonar bilateral que puede corresponder a edema pulmonar o a linfangitis. Adenopatías mediastínicas, hiliares y supraclaviculares. Nódulos pulmonares bilaterales de naturaleza indeterminada. Ateromatosis calcificada aortocoronaria.